Tomografía computada de tórax
Hallazgos: Tráquea y bronquios principales permeables. Leve engrosamiento intersticial peribronquial bilateral. Pequeños focos de condensación, de relleno alveolar y opacidades nodulares mal definidas de mayor cuantía en lóbulos superior e inferior derechos, LM y lóbulo inferior izquierdo. Algunas opacidades nodulares presentan morfología de árbol en brote. Bronquiectasias principalmente del lóbulo superior derecho, LM y ambos lóbulos inferiores de mayor cuantía a derecha. Múltiples tapones mucosos, con algunas calcificaciones y bandas parenquimatosas de aspecto atelectásico de similar distribución. Elementos de sutura mediastínicas en ambos lóbulos superiores Pericardio sin alteraciones. No se observa derrame pleural. Corazón de tamaño normal. Grandes vasos mediastínicos de calibre y trayecto conservados. No se identifican adenopatías mediastínicas ni axilares. Linfonodo calcificado en espacio prevascular. Esqueleto torácico sin lesiones de aspecto destructivo ni infiltrativo evidentes. Desviación escoliótica de la columna tóraco-lumbar.
Impresión diagnóstica: Múltiples pequeños focos de condensación y opacidades nodulares mal definidas bilaterales, de aspecto inflamatorio infeccioso. Considerar dentro de las posibilidades germen atípico. Bronquiectasias pulmonares bilaterales e imágenes de impactación mucosa.